Tomografía computada de tórax
Hallazgos: Tráquea y bronquios principales permeables. Engrosamiento difuso de las paredes bronquiales. Múltiples focos peribronquiales de condensación, en ambos campos pulmonares, no cavitados y que hacia lóbulos inferiores, especialmente a izquierda adquieren morfología en árbol en brote. La densidad del parénquima pulmonar es marcadamente inhomogénea, con extensas áreas de menor densidad e hipovasculares, especialmente en la língula y lóbulo inferior izquierdo. No hay lesiones pulmonares cavitadas. Aorta y arteria pulmonar de calibre normal. Corazón de tamaño conservado. No hay derrame pleural ni pericárdico. Adenopatías axilares bilaterales.
Impresión: Patrón de relleno alveolar multifocal, compatible con bronconeumonía de origen infecciosa, aunque no específico para infección por Pneumocystis. Signos de bronquiolitis obliterativa. Adenopatías axilares bilaterales.